INFORME DE TC DE TÓRAX
HALLAZGOS: Tiroidectomía. Tráquea y bronquios principales permeables. No observo nódulos ni masas pulmonares. No hay signos de derrame pleural. A la altura del ligamento pulmonar inferior izquierdo se observa una lesión nodular de 1.9 cms compatible con adenopatía de, la cuál amputa la vena pulmonar inferior izquierda. Aorta y arteria pulmonar de calibre normal. Hay calcificaciones finas en las paredes de la aorta. Esófago torácico de características normales.
IMPRESIÓN: Adenopatía del ligamento pulmonar inferior izquierdo con obstrucción de la vena pulmonar inferior izquierda.